TC DE TÓRAX

HALLAZGOS:
Se logra adecuado contraste a nivel de arteria pulmonar y ramas segmentarias. Tromboembolismo pulmonar agudo masivo, que compromete las ramas para los segmentos lingular y del lóbulo inferior a izquierda y las ramas del lóbulo medio e inferior a la derecha. Arteria pulmonar a nivel de la bifurcación con leve dilatación. Aumento relativo del volumen del VD respecto a su contralateral, lo que refleja sobrecarga. Restantes grandes vasos mediastínicos de trayecto y calibre normal. Árbol tráqueo-bronquial principal permeable. Bandas atelectásicas subsegmentarias bibasales. No se observan focos de condensación ni nódulos de aspecto sospechoso. No hay derrame pleural ni pericárdico. Linfonodos mediastínicos de tamaño dentro de límites normales.

IMPRESIÓN:
Tromboembolismo pulmonar agudo con signos de sobrecarga ventricular derecha.